Tomografía computada de tórax
Antecedentes clínicos: CA de colon en tratamiento. Se cuenta con informe de tomografía previa.
Hallazgos: Tráquea y bronquios permeables, de calibre conservado. Parénquima pulmonar sin focos de condensación ni nódulos sospechosos. En ambos lóbulos inferiores se observa aumento atenuación en vidrio esmerilado de predominio posterior, asociado a opacidades reticulares escaso relleno alveolar, en algunas zonas con respectos su pleural. Foco de relleno alveolar periférico en el segmento posterior del lóbulo superior derecho y escasos imágenes peribronquiales en el lóbulo superior izquierdo. Leves cambios cicatriciales apicales. Superficies pleurales normales, sin derrame. Aorta torácica y arteria pulmonar de calibre conservado. Corazón de tamaño normal. No se observan adenopatías hiliares o mediastínicas. Linfonodos cervicales inferiores y axilares normales. Vía venosa con extremo en vena cava superior. Esófago distendido con líquido en su interior. Estructura ósea sin lesiones destructivas o infiltrativas.
Impresión: Examen sin hallazgos sugerentes de diseminación en el tórax. Las alteraciones visualizadas en el parénquima pulmonar pueden corresponder a un compromiso inflamatorio-infeccioso. Se sugiere controlar.